Hallazgos:
Árbol traqueo-bronquial principal permeable. No se observa focos de condensación. Dos nódulos de 5 mm sólidos en el segmento apicoposterior del lóbulo superior izquierdo (imagen 163) y otro en el segmento superior del lóbulo inferior izquierdo (imagen 159). Bandas atelectásicas en el segmento superior del lóbulo inferior derecho. No se observa derrame pleural. Corazón de tamaño normal. Superficie pericárdica sin alteraciones. Calcificaciones en arterias coronarias. Grandes vasos mediastínicos de calibre conservados. Linfonodo hiliar derecho calcificado. Linfonodos paracardíacos y retrocrurales de hasta 6 mm. No se observan lesiones óseas destructivas. Espondilosis dorsal. Reservorio de quimioterapia pectoral izquierdo con extremo distal de catéter en vena cava superior. Marcapasos pectoral izquierdo con extremos electrodos en orejuela derecha y tercio apical del VD, este último transmural en 2 mm, sin hematomas adyacentes.

Impresión:
Pequeños nódulos pulmonares izquierdos de naturaleza indeterminada. Ateromatosis coronaria.